TOMOGRAFÍA COMPUTADA DE TÓRAX

HALLAZGOS:
Vía aérea principal permeable. No se identifican imágenes de condensación ni nódulos sospechosos. Pequeño nódulo de 3 mm con patrón de calcificación benigno en segmento superior del LSD. No se identifica derrame pleural ni neumotórax. Corazón de tamaño normal. No se identifica derrame pericárdico. Grandes vasos mediastínicos de trayecto y calibre normales. No se observa linfonodos hiliares ni mediastínicos aumentados de tamaño. Linfonodos supraclaviculares discretamente aumentados de tamaño. No se identifica lesiones óseas traumáticas ni destructivas.

IMPRESIÓN DIAGNÓSTICA:
Adenopatías supraclaviculares de aspecto indeterminado. Resto del examen sin hallazgos patológicos.